Hallazgos:
Drenaje pleural izquierdo con su extremo distal en el tercio superior. Pequeño neumotórax residual anterior. Derrame pleural izquierdo de moderada cuantía. Bandas atelectásicas bilaterales. Vasos mediastínicos de trayecto y calibre normal. No se observa linfonodos mediastínicos aumentados de tamaño. Corazón de tamaño normal. Numerosos osteocondromas en escápula derecha y costales. Uno de ellos en el arco anterior de la 2° costilla izquierda presenta matriz condroidea sugerente de malignización. Lesiones focales escleróticas en cuerpos vertebrales dorsales, compatibles con lesiones secundarias.